Hallazgos:
Examen técnicamente adecuado, con buena opacificación de la arteria pulmonar y sus ramas. No se observan defectos de llene en el árbol arterial pulmonar compatibles con trombos. Tronco de la arteria pulmonar de 28 mm de diámetro. Aumento de tamaño cardíaco , crecimiento biauricular. La relación VD/VI se mantiene < 1. Calcificaciones coronarias. Grandes vasos mediastínicos sin alteraciones. Calcificaciones parietales en la aorta, que se extienden a los vasos supraaórticos, particularmente a subclavia derecha y emergencia de la carótida común del mismo lado. Linfonodos paratraqueales derechas de hasta 11 mm. Derrame pleural moderado bilateral e intercisural izquierdo, asociado a atelectasias subsegmentarias bibasales. Árbol traqueo-bronquial principal permeable. Pulmones poco insuflados, sin imágenes de condensación ni nódulos. Secuela de fractura del séptimo arco costal posterior izquierdo. No se observan lesiones traumáticas agudas ni destructivas en el resto del esqueleto torácico. Moderados cambios degenerativos multisegmentarios. Incidentalmente se observa ascitis en el espacio perihepático

Impresión diagnóstica:
Examen sin evidencias de tromboembolismo pulmonar. Derrame pleural bilateral moderado. Ateromatosis de aorta, vasos supraaórticos y coronarias. Cardiomegalia, crecimiento auricular. Fractura antigua del 7mo arco costal posterior izquierdo Ascitis.